HALLAZGOS: Árbol traqueo-bronquial principal permeable. Cambios post quirúrgicos en esófago distal. Nódulo sólido de 3 mm en el lóbulo medio (imagen 180), sin cambios. No han aparecido otros nódulos. Superficies pleurales y pericardio sin alteraciones. Corazón de tamaño normal, con calcificaciones coronarias. Grandes vasos mediastínicos de calibre normal. No se observa adenopatías mediastínicas. Esqueleto torácico sin lesiones traumáticas ni infiltrativas.
IMPRESIÓN: Pequeño nódulo pulmonar en lóbulo medio, sin cambios. Ateromatosis coronaria.